Informe de TC de tórax
Descripción de hallazgos: Vía aérea principal permeable. No se observa focos de condensación ni nódulos pulmonares. Superficie pleural lisa, sin derrame. Grandes vasos mediastínicos permeables y de calibre normal. Corazón de tamaño normal, no se observa derrame pericárdico. Linfonodos mediastínicos normales, pequeñas calcificaciones en linfonodos del hilio pulmonar derecho. Pequeños nódulos tiroideos hipodensos bilaterales. Cambios quirúrgicos en vértebra T11. Pequeñas imágenes hipodensas en el esqueleto axial, inespecíficas y sin cambios.
Impresión: Nódulos tiroideos. Resto del estudio sin variaciones.